TOMOGRAFÍA COMPUTADA DE TÓRAX

HALLAZGOS:
Se logra adecuado contraste a nivel de arteria pulmonar y ramas segmentarias. No se observan defectos de llene sugerentes de trombos. Arteria pulmonar a nivel de la bifurcación de calibre normal. Cámaras cardiacas de tamaño normal, sin desviación de septo y con relación VD/VI menor a 1. Árbol tráqueo-bronquial principal permeable. Grandes vasos mediastínicos de trayecto y calibre normal. Pulmones poco insuflados, se observa una opacidad mal delimitada en el lóbulo superior derecho asociado a densidades lineales de aspecto secuelar. Múltiples nódulos calcificados menores a 1 cm en língula y en el lóbulo superior izquierdo. No se observa derrame pleural. No se observa linfonodos mediastínicos aumentados de tamaño.

IMPRESIÓN:
Examen negativo para tromboembolismo pulmonar. Pequeños nódulos calcificados en el lobulo superior izquierdo. Lesiones de aspecto secuelar en el lóbulo superior derecho.